Informe de TC de tórax

Hallazgos:
Árbol traqueo bronquial principal permeable, ya no se observa la ocupación del lumen de los bronquios descrito previamente. El derrame pleural derecho se ha resuelto en relación a la instalación de un tubo de drenaje pleural ipsilateral se observa el ingreso en 6º espacio intercostal del arco posterior derecho, el cual su extremo distal se encuentra a la altura del lóbulo medio, bien posicionado. Foco de condensación y atelectasia actualmente parcial del lóbulo inferior derecho y lóbulo medio. Ha aumentado el derrame pleural izquierdo, actualmente de moderada cuantía, con densidad en rango líquido, sin evidente engrosamiento pleural. Condensación y atelectasia del LII asociado al derrame. Además algunas opacidades en vidrio esmerilado, ubicadas en lóbulo superior izquierdo periféricas. No se observan nódulos sólidos mayores a 3 mm. Corazón de tamaño normal. Grandes vasos mediastínicos son de trayecto y calibre normales, aorta ascendente mide 38 mm, la descendente 25 y el tronco de la arteria pulmonar 27 mm. Placas ateromatosas calcificadas en aorta y arterias coronarias. Catéter yugular izquierdo con extremo distal en vena cava superior. No se observan linfonodos mediastínicos aumentados de tamaño. Fractura por aplastamiento del cuerpo vertebral de D5-D6 y D10. Fractura de 1ª , 2ª y 3ª costilla izquierda. Fractura de tercio proximal del cuerpo esternal, sin cambios.

Impresión:
Condensación y atelectasia parcial del lóbulo inferior derecho y lóbulo medio. Moderado derrame pleural izquierdo. Condensación y atelectasia del lóbulo inferior izquierdo asociado al derrame. Fracturas esternales costales superior a izquierda y cuerpo vertebrales desde D5-D6 y D10 sin cambios. Ateromatosis aortocoronaria con placas calcificadas.